Hallazgos:
Tráquea y bronquios principales permeables y de calibre conservado. Tubo traqueal bien situado. Condensación en ambos lóbulos inferiores que comprometen los segmentos posteriores, asociado a leve derrame pleural. En el resto del parénquima pulmonar no se observan alteraciones. Grandes vasos de configuración y calibre conservado. Corazón de tamaño normal. En el tronco anterior de la arteria pulmonar, arteria para el lóbulo inferior y el segmento superior del lóbulo inferior se observan defectos de llene en el territorio vascular pulmonar compatible con tromboembolismo. No se observan linfonodos hiliares o mediastínicos aumentados de tamaño. Glándulas suprarrenales normales.

Impresión:
Condensación en ambos lóbulos inferiores asociado a leve derrame pleural. Hallazgos tomográficos compatibles con tromboembolismo pulmonar.